TC de tórax

Descripción de hallazgos:
Examen técnicamente adecuado, con buena opacificación de la arteria pulmonar y sus ramas No se observan defectos de llene en el árbol arterial pulmonar hasta nivel segmentario compatibles con trombos. Tronco de la arteria pulmonar de 28 mm de diámetro. Corazón aumentado de tamaño a expensas de ambas cámaras. Derrame pericárdico laminar, sin cambios Colección hemática cervical derecha conocida, sin variaciones significativas. Persisten múltiples adenopatías cervicales, supraclaviculares, axilares, retropectorales y mediastínicas. Tráquea y bronquios principales permeables. Tubo endotraqueal con extremo distal de 50 mm de la carina, sin cambios Han aumentado las imágenes de condensación de ambos campos pulmonares, leve predominio periférico bilateral y con mayor compromiso basal izquierdo. Atelectasia - Condensación del lóbulo medio no presente en estudio previo. También ha aumentado el hemotórax derecho, actualmente de severa cuantía y menor densidad, y ha aparecido leve derrame pleural izquierdo. Fractura esternal reciente sin cambios. Vías venosas centrales izquierdas con sus extremos en vena cava superior y atrio derecho. Sonda de alimentación con extremo infradiafragmático. El resto del examen no muestra variaciones significativas que consignar.

Impresión:
Examen sin evidencias de tromboembolismo pulmonar. Mayor compromiso del parénquima pulmonar con aumento de focos de relleno alveolar en bilaterales con predominio basal izquierdo y atelectasia - condensación del lóbulo medio no presente en estudio previo. Aumento del hemotórax derecho actualmente de severa cuantía y aparición de derrame pleural izquierdo. Persistencia de múltiples adenopatías cervicales y mediastínicas conocidas, sin variaciones significativas. Resto del examen sin variaciones significativas que consignar.